Tomografía computada de tórax
Hallazgos: Árbol traqueo-bronquial principal permeable. Pulmones sin imágenes de condensación Nódulo endobronquial de 7 mm en el segmento lateral del LII sin cambios (imagen 189). Nódulos pulmonares sólidos, bilaterales, calcificados, el mayor de 5 mm (imagen 117) de igual tamaño y características. No han aparecido nuevos nódulos. Enfisema centrolobulillar de predominio en los lóbulos superiores. Superficies pleurales y pericardio sin alteraciones. Corazón de tamaño normal. Grandes vasos mediastínicos de calibre y trayecto normales. Linfonodo paratraqueal izquierdo de 9 mm, sin cambios, algunos otros linfonodos con calcificaciones en su interior sin cambios. Espondilosis dorsal. Esqueleto torácico sin lesiones traumáticas ni infiltrativas. Reservorio de quimioterapia en región pectoral izquierda, con extremo distal en vena cava superior.
Impresión diagnóstica: Nódulos pulmonares bilaterales estables. Enfisema pulmonar.